Hallazgos:
Vía aerea central permeable. Leve enfisema paraseptal de lóbulos superiores, sin cambos. Han aparecido múltiples opacidades nodulares parenquimatosas bilaterales de distribución al azar, de predominio hacia la periferia en las bases, asociadas a algunas imágenes centrolobulillares de árbol en brote. Ha disminuido significativamente el engrosamiento del intersticio pulmonar axial y periférico, visible en examen previo. Atelectasia de lóbulo inferior derecho asociado a significativo aumento del derrame pleural principalmente a derecha donde se observa heterogéneo y con distribución que sugiere derrame loculado. A izquierda persiste derrame pleural de similar cuantía. Grandes vasos mediastínicos de trayecto y calibre normales. Catéter venoso central con su extremo distal en vena cava superior. Ateromatosis cálcica en arco aórtico y arterias coronarias. Corazón de tamaño normal. Grandes vasos mediastínicos de trayecto y calibre normales. Esófago distendido con contenido endoluminal. No se observan linfonodos mediastínicos aumentados de tamaño. Resto sin cambios significativos.

Impresión:
Múltiples nódulos pulmonares de distribución al azar cuyas características hacen plantear como primera posibilidad diagnóstica una embolía séptica. Derrame pleural bilateral, posiblemente loculado a derecha, este de mayor cuantía. Disminución de edema pulmonar. Atelectasia lóbulo inferior derecho. Ateromatosis cálcica en arco aórtico y arterias coronarias. Resto sin cambios significativos.